TC de tórax
Hallazgos: Árbol traqueo-bronquial principal permeable. Escasas secreciones a nivel de la tráquea. Áreas parcheadas de vidrio esmerilado subpleurales en ambos lóbulos inferiores. No se identifican nódulos sospechosos. Superficies pleurales y pericardio sin alteraciones. Corazón de tamaño normal. Grandes vasos mediastínicos de trayecto y calibre normales. No se observan linfonodos mediastínicos aumentados de tamaño. Esqueleto torácico sin lesiones traumáticas ni destructivas.
Impresión diagnóstica: Focos de vidrio esmerilado subpleurales en ambos lóbulos inferiores, inespecífico.